Informe de TC de tórax
Hallazgos: Examen con adecuada opacificación del tronco de la arteria pulmonar y sus ramas, sin identificarse defectos de llene compatibles con trombos. Dilatación del tronco de la arteria pulmonar de hasta 38 mm, sin cambios. Restantes grandes vasos mediastínicos de calibre normal. Cardiomegalia con dilatación del ventrículo izquierdo, sin cambios. Relación VD/VI menor a 1. Leve derrame pericárdico. Adenopatía aortopulmonar de 10 mm. Leve a moderado derrame pleural bilateral de predominio izquierdo, de discreta menor cuantía. Pulmones hipoinsuflados. Vía aérea principal permeable. No se observan focos de condensación. Engrosamiento septal liso bilateral, mayor a izquierda. Atelectasia casi total del lóbulo inferior izquierdo y parcial del lóbulo inferior derecho. Bandas atelectásicas en el lóbulo medio. No se observan lesiones óseas de aspecto agresivo. Fractura del aspecto anterolateral de la quinta costilla izquierda. Discreto acuñamiento anterior de C7. Colecistolitiasis. Adenopatías en el ligamento gastrohepático y en el hilio hepático de hasta 17 mm. Divertículos colónicos.
Impresión: Examen sin evidencia de tromboembolismo pulmonar. Cardiomegalia con dilatación del ventrículo izquierdo, sin variaciones. Leve derrame pericárdico. Leve a moderado derrame pleural bilateral, de discreta menor cuantía. Atelectasia casi total del lóbulo inferior izquierdo y parcial del lóbulo inferior derecho. Dilatación de la arteria pulmonar, inespecífico, sin cambios. Adenopatía aortopulmonar.